TOMOGRAFÍA COMPUTADA DE TÓRAX
DESCRIPCIÓN DE HALLAZGOS: Adecuada opacificación de la arteria pulmonar y sus ramas, sin identificarse defectos de llene compatibles con trombos. Tronco de la arteria pulmonar de 26 mm de diámetro, normal. Corazón de tamaño normal. Aorta y vasos supra-aorticos de calibre normal, permeables. Arco bovino como variante anatómica. No se observa flap de disección, sangrado activo ni dilataciones aneurismáticas. Vena cava superior y sistema ácigos permeable. No se observa adenopatías mediastínicas. Linfonodo paracardiaco derecho de 8 mm en su eje mayor. Superficies pleurales y pericardio sin alteraciones. No se observa derrame pleural. Árbol traqueo-bronquial principal permeable. Algunas bronquiectasias bilaterales. Arquitectura pulmonar conservada, sin imágenes de condensación ni nódulos. Atelectasias subsegmentarias en lóbulo medio y língula. Esqueleto torácico sin lesiones traumáticas ni infiltrativas evidentes. Tiroides de tamaño aumentado con al menos un nódulo derecho de 7 mm.
IMPRESIÓN: AngioTC de tórax sin hallazgos significativos. Atelectasias subsegmentarias en lóbulo medio y língula. Bronquiectasias bilaterales aisladas. Bocio difuso. Nódulo tiroideo derecho.